Tomografía computada de tórax
Hallazgos: Examen con artefacto de movimiento, lo que limita la interpretación de las imágenes. Aorta torácica de calibre y trayecto conservados en todos sus segmentos. Escasa ateromatosis calcificada del arco aórtico. Medidas de la aorta: Segmento Medida (mm) Anillo valvular aórtico 25 mm Porción sinusal 37 mm Unión sino-tubular 33 mm Aorta ascendente proximal 31 mm Aorta ascendente distal 32 mm Arco aórtico transverso 30 mm Arco aórtico distal 30 mm Istmo 23 mm Aorta descendente 24 mm Aorta infradiafragmática 22 mm Aorta a la altura del tronco celíaco 22 mm Aorta a la altura de la arteria mesentérica superior 18 mm Aorta a la altura de las arterias renales 18 mm Aorta infrarrenal 15 mm Tronco de la arteria pulmonar de 27 mm de diámetro. Corazón de tamaño normal. Ateromas calcificados de arterias coronarias. Adenopatía paratraqueal inferior derecha de 12 mm. Resto de los linfonodos mediastínicos de tamaño normal. Superficies pleurales y pericardio sin alteraciones. Árbol traqueo-bronquial principal permeable. Pulmones adecuadamente insuflados, sin imágenes de condensación ni nódulos. Engrosamiento septal interlobulillar bilateral periférico. Esqueleto torácico sin lesiones. Ancla metálica en la cabeza humeral derecha. Divertículos de colon descendente sin signos de complicación.
Impresión: Examen sin evidencias de disección aórtica. Enfermedad pulmonar intersticial con elementos de fibrosis. Ateromatosis aorto-coronaria. Divertículos de colon descendente sin signos de complicación.